Hallazgos: Tráquea y bronquios principales permeables, de calibre conservado. Nódulo subpleural en vidrio esmerilado en el segmento superior del lóbulo inferior izquierdo (imagen 138), que mide 5 mm y que previamente era de mayor densidad. Persisten los nódulos pulmonares del segmento apical y posterior del lóbulo superior derecho (imagen 81) que miden 4 mm, el nódulo del segmento lateral del lóbulo medio de 4 mm (imagen 216) y el nódulo cisural de 3 mm (imagen 120), todos ellos sin cambios significativos. Nódulos menores de 4 mm, en cisuras y subpleurales, con características sugerentes de linfonodos intrapulmonares, sin variación. Sin condensación, derrame pleural ni neumotórax. No se observa linfonodos mediastínicos mayores de 10 mm. Corazón de tamaño normal. Sin derrame pericárdico. Calcificaciones en arterias coronarias. Grandes vasos mediastínicos de trayecto y calibre normal. Ateromatosis con placas calcificadas en arco aórtico y aorta descendente. Esqueleto torácico sin lesiones infiltrativas ni traumáticas evidentes. Discopatía degenerativa de la columna dorsal. Nódulo en el lóbulo tiroideo izquierdo, hipodenso, que mide 20 mm en su diámetro mayor. Reservorio de quimioterapia subcutáneo pectoral derecho con extremo de catéter en vena cava superior.
Impresión: Nódulos pulmonares bilaterales, sin cambios. Nódulo tiroideo izquierdo. Ateromatosis aórtica.